Informe de TC de tórax
Descripción de hallazgos: Vía aérea principal permeable. Compromiso pulmonar bilateral caracterizado por opacidades en vidrio esmerilado de distribución en parche, de predominio peribroncovascular, mayor en los lóbulos superiores, con algunas densidades centro-lobulillares en vidrio esmerilado, y bronquiectasia y bronquioelectasias por tracción, también con compromiso cortical. Estas últimas han aumentado respecto a estudio previo, especialmente en el lóbulo superior derecho y lóbulo medio. No se observa derrame pleural. Sutura metálica y cambios de aspecto post quirúrgico en la periferia del pulmón derecho. Tronco de la arteria pulmonar aumentado de calibre hasta 39 mm. Corazón aumentado de tamaño. Aorta torácica de calibre conservado. Linfonodos mediastínicos levemente aumentados de tamaño. Algunas imágenes quísticas de pared fina en segmento basal anterior del lóbulo inferior derecho y basal posterior del lóbulo inferior izquierdo, sin cambios.
Impresión: Enfermedad pulmonar difusa fibrosante, con patrón inconsistente con UIP, con aumento del compromiso respecto a estudio previo. Aumento de calibre del tronco de la arteria pulmonar sugerente de hipertensión pulmonar.